TC de tórax
Hallazgos: Tráquea y bronquios principales permeables, de calibre normal. Pulmones adecuadamente insuflados, sin condensación, nódulos, ni neumotórax. Atelectasias subsegmentarias basales bilaterales. Derrame pleural laminar bilateral. No se observa linfonodos mediastínicos mayores de 10 mm. Corazón de tamaño normal. Derrame pericárdico leve. Grandes vasos mediastínicos de trayecto y calibre normal. Ateromatosis calcificada aórtica. Calcificación severa de arterias coronarias. Esqueleto torácico sin lesiones infiltrativas ni traumáticas evidentes. En la imagen de abdomen superior se aprecia ascitis leve. Edema generalizado del tejido adiposo subcutáneo y mediastínico.
Impresión: Leve derrame pleural y pericárdico, ascitis, edema generalizado. Ateromatosis aortocoronaria. Atelectasias bibasales.